TC de tórax
Hallazgos: Tráquea y bronquios principales permeables. No se identifican foco de condensación. Tampoco se observa nódulos pulmonares sospechosos. Superficies pleurales sin alteraciones, sin derrame. Corazón de tamaño normal. Leve cantidad de liquido pericárdico en las porciones declives del receso anterior y seno transverso. No se identifica engrosamiento de sus hojas ni nódulos. No se identifican adenopatías mediastínicas ni axilares. Ateromatosis cálcica excéntrica del cayado aórtico y de la aorta abdominal. Los restantes vasos mediastínicos impresionan de calibre y trayecto conservados. Tiroides de contornos nodulares y aumentada de volumen, en particular del lóbulo derecho. Esqueleto torácico visible sin lesiones destructivas. Vesícula biliar distendida, con un contenido denso en su interior.
Impresión: Leve derrame pericárdico. Ateromatosis aórtica. Colecistolitiasis. Bocio leve.